TC DE TÓRAX

HALLAZGOS:
Fractura conminuta del tercio proximal de la clavícula derecha, sin cambios significativos con respecto al estudio previo. Fracturas lineales no desplazadas, en los arcos posteriores de la 1° a 10° costillas derechas, en vías de consolidación. En la fractura de la novena costillas se observa la altura de la articulación con la porción tranversa. Fracturas lineales no desplazadas, en vías de consolidación, en segmentos medios de la 3° a 7° costillas derechas. Fracturas conminutas a nivel de la unión condroesternal de la 1° costilla. Fractura lineales no desplazadas de apófisis transversa de primera cuarta vértebra derecha. Árbol traqueo-bronquial principal permeable. Pulmones hipoinsuflados, sin imágenes de condensación ni nódulos sospechosos mayores de 6 mm. Atelectasias subsegmentarias en los segmentos posteriores, en el lóbulo medio y la língula, sin cambios significativos. Superficies pleurales y pericardio sin alteraciones. Corazón de tamaño normal. Calcificaciones en arterias coronarias. No se observan adenopatías hiliares o mediastínicas. El resto del estudio no muestra nuevos hallazgos de relevancia que consignar.

IMPRESIÓN:
Fracturas costales múltiples y de apófisis transversas derechas, en vías de consolidación. Fractura conminuta de la clavícula derecha. Atelectasias subsegmentarias multilobares, sin cambios significativos con respecto al estudio previo. Adenopatía paratraqueal derecha, sin cambios.